Antecedentes clínicos densidad de Ca de endometrio en etapificación. Hallazgos Tráquea y bronquios de calibre normal, permeables Anomalía en la segmentación bronquial izquierda con disminución de volumen de pulmón izquierdo. No se identifican lesiones nodulares pulmonares ni áreas de condensación. Banda lineal parenquimatosa fibro retráctil en lóbulo superior izquierdo. No hay evidencia derrame pleural. Corazón de tamaño normal, como variante anatómica se observa falta de incorporación de las venas pulmonares a la aurícula izquierda. Arteria pulmonar de calibre normal. Aorta calibre y trayecto normales. Tronco vasculares supraaórticos de calibre normales. No se identifican adenopatías mediastino. Se observa leve ascenso de la unión esofagogástrica con caracteres de hernia. Glándula tiroides con nódulo hipodenso de 9 mm. No se identifican lesiones óseas destructivas.

Impresión diagnóstica:
Control Ca de endometrio. Examen sin evidencias de diseminación al tórax por su enfermedad de base. Pequeña hernia del hiato por deslizamiento. Nódulo tiroideo.